INFORME DE TC DE TÓRAX

DESCRIPCIÓN DE HALLAZGOS:
Árbol traqueo-bronquial principal permeable. Leve cantidad de derrame pleural mayor a derecha, con condensación atelectásica basal derecha. Corazón aumentado de tamaño, con extensas calcificaciones de arterias coronarias y de la válvula mitral. Leve cantidad de derrame pericárdico, principalmente periaortico. Grandes vasos mediastínicos de trayecto y calibre normales. Ateromatosis cálcica de la aorta torácica y sus principales ramas. No se observan linfonodos mediastínicos aumentados de tamaño. Gran nódulo tiroideo izquierdo, heterogéneo, con algunas calcificaciones, de 4 cm de diámetro mayor. Esqueleto torácico sin lesiones traumáticas ni infiltrativas evidentes.

IMPRESIÓN:
Leve cantidad de derrame pleural mayor a derecha, con condensación atelectásica basal derecha. Leve cardiomegalia y calcificación de la válvula mitral. Leve derrame pericárdico. Ateromatosis cálcica aórtico-coronarias y de sus principales ramas. Nódulo tiroideo izquierdo, se sugiere estudio dirigido.